TC DE TÓRAX
DESCRIPCIÓN DE HALLAZGOS: Examen con buena opacificación de la arteria pulmonar y sus ramas, pero con artefacto de movimiento y adquisiciones en espiración. No se observan defectos de llene en el árbol arterial pulmonar compatibles con trombos. Tronco de la arteria pulmonar de 36 mm de diámetro. La aorta ascendente mide 35 mm. Como variante anatómica se observa origen de la arteria carótida izquierda a partir del tronco braquicefálico derecho. Se observan placas de ateroma calcificadas en aorta torácica, arterias coronarias y troncos supraaórticos. Cardiomegalia, con aumento de tamaño de la aurícula izquierda, asociado a calcificación del anillo valvular mitral. No se observan linfonodos mediastínicos aumentados de tamaño. Superficies pleurales y pericardio sin alteraciones. Árbol traqueo-bronquial principal permeable. En estas adquisiciones espiradas se observa extenso patrón en mosaico asociado a dilatación de los segmentos intraparenquimatosos de las arterias pulmonares. No se observan imágenes de condensación. Cambios degenerativos glenohumerales bilaterales. Esqueleto torácico sin lesiones traumáticas ni infiltrativas evidentes.
IMPRESIÓN: Examen sin evidencias de tromboembolismo pulmonar agudo. Signos de hipertensión pulmonar caracterizados por dilatación del tronco de la arteria pulmonar y de ramas segmentarias, asociado a patrón en mosaico de perfusión que pueden estar en el contexto de TEP crónico. Cardiomegalia, con dilatación de la aurícula izquierda. Ateromatosis cálcica aórtica, de troncos supraaórticos y de coronarias.